Informe de TC de tórax
Hallazgos: Árbol traqueo-bronquial principal permeable. Pulmones sin imágenes de condensación. En el lóbulo superior derecho han aparecido dos opacidades focales mal delimitadas, una de 9 mm con bordes espiculados (imagen 139) y otra más caudal de 8 mm con un tenue componente de vidrio esmerilado periférico (imagen 155). Se identifica además pequeñas opacidades nodulares en vidrio esmerilado difuso, con engrosamiento de las paredes de bronquiolos adyacentes (imagen 154). No se observan cambios en las alteraciones descritas en relación a síndrome veno lobar congénito. Banda cicatricial post lobectomía superior izquierda, sin cambios. Superficies pleurales y pericardio sin alteraciones. Corazón en dextro-posición sin alteraciones. Grandes vasos mediastínicos de trayecto y calibre normales. No se observan linfonodos mediastínicos aumentados de tamaño. Esqueleto torácico sin lesiones traumáticas ni infiltrativas evidentes.
Impresión: La opacidades focales descritas en lóbulo superior derecho plantea diagnóstico diferencial entre lesiones inflamatorias versus neoplasia, se sugiere controlar con tomografía computada en tres meses. Resto del estudio sin cambios significativos.